TC de tórax

Hallazgos:
Adecuada opacificación del tronco pulmonar y sus ramas segmentarias. Tronco pulmonar aumentado de calibre, mide 33 mm. Tronco pulmonar, sus ramas principales y segmentarias permeables, sin defectos de llene endoluminales sugerentes de trombosis. Corazón prominente en el atrio derecho. Adecuada relación VI/VD. Aorta permeable y de calibre conservado. Ateromatosis en el origen de la arteria subclavia izquierda, sin estenosis significativa. Reservorio de quimioterapia pectoral derecho, con catéter en unión cavo - atrial. Enfisema de partes blandas perirreservorio. Derrame pleural derecho laminar. No se observa derrame pericárdico. Conglomerados adenopáticos hiliares e peribronquiales bilateral, con infiltración bronquial y vascular, sin cambios significativos. Han aparecido extensos focos parcheados de vidrio esmerilado condensantes a derecha, de predominio peribroncovascular. Engrosamiento septal bilateral más destacado a derecha y más evidente que en estudio anterior. Opacidades nodulares y de ocupación del espacio aéreo irregulares bilaterales, sin cambios, compatibles con compromiso secundario. Resto sin cambios.

Impresión diagnóstica:
Examen sin evidencia de tromboembolismo pulmonar actual. Focos de vidrio esmerilado y condensaciones multifocales a derecha de reciente aparición, asociado a leve derrame pleural derecho, que pueden ser secundarias a edema o un compromiso inflamatorio. Extenso compromiso neoplásico mamario izquierdo, con conglomerados mediastínicos, axilares e implantes pulmonares bilaterales, sin cambios.